TC de tórax

Hallazgos:
Árbol traqueo-bronquial principal permeable. Pequeño traqueocele posterolateral derecho, no complicado. No se observa foco de condensación ni nódulos sospechosos. Nódulo calcificado en lóbulo superior izquierdo (imagen 116, serie 1), benigno. Corazón de tamaño normal. Pericardio fino, sin derrame. No se observa derrame pleural. Aorta torácica de calibre normal en todos sus segmentos. Mínima calcificación en el arco aórtico y en subclavia derecha. Dilatación del tronco de la arteria pulmonar, que mide 32 mm. No se identifican linfonodos mediastínicos mayores de 10 mm. En el esqueleto torácico no se observan lesiones óseas destructivas.

Impresión:
Dilatación del tronco de la arteria pulmonar (32mm). Mínima ateromatosis cálcica aórtica y supra aórtica.